TC de tórax

Hallazgos:
Arbol tráqueo bronquial principal permeable. En el lóbulo superior derecho se observa varios nodulos centrolobulillares de 5 a 6 mm de diámetro, y una opacidad de mayor tamaño (18 mm) con bronquios dilatados en su espesor, posiblemente de tipo cicatricial. Bronquiectasias cilíndricas y varicosas en el pulmón derecho. Impactación mucosa de bronquios subsegmentarios en ambos pulmones. Superficies pleurales sin alteraciones. Corazón de tamaño normal. Pericardio sin alteraciones. Grandes vasos mediastínicos de trayecto y calibre normales. No se observan linfonodos mediastínicos aumentados de tamaño. Linfonodos axilares aumentados de tamaño, mayores a derecha de hasta 22 mm. en su eje menor. Esqueleto torácico sin alteraciones. Catéter venoso central con reservorio en pared torácica izquierda , con extremo distal en vena cava superior.

Impresión diagnóstica:
Examen sin hallazgos de diseminación intratorácica de su patología de base. Adenopatías axilares bilaterales, concordante con diagnóstico de referencia. Lesiones de aspecto residual en el lóbulo superior derecho (posiblemente post TBC). No es posible descartar actividad con este método. Patología de la vía aérea (bronquiectasias e impactación mucosa de bronquios subsegmentarios).